Hallazgos: Árbol traqueo-bronquial principal permeable. Pulmones adecuadamente insuflados, sin imágenes de condensación ni nódulos. Superficies pleurales y pericardio sin alteraciones. Corazón de tamaño normal. Grandes vasos mediastínicos de trayecto y calibre normales. No se observan linfonodos mediastínicos aumentados de tamaño. Tejido timico en el mediastino anterior. Esqueleto torácico sin lesiones traumáticas ni infiltrativas evidentes. Dirigidamente se evalúa la parrilla costal izquierda visualizándose mínima incurvación anterior en la unión entre los arcos costales y cartílago costal a nivel de la 7ma
Impresión: Examen sin hallazgos patológicos significativos.